TC DE TÓRAX
HALLAZGOS: Tráquea y bronquios principales permeables, de calibre normal. Derrame pleural extenso a izquierda y moderado a derecha, este ultimo con componente intracisural. . Atelectasia pasiva completa del lóbulo inferior izquierdo y atelectasias pasivas de los segmentos basales de lóbulo inferior derecho y de língula inferior. No se observa condensación, nódulos ni neumotórax. No se observa linfonodos mediastínicos mayores de 10 mm. Corazón de tamaño aumentado secundario a dilatación de ambas aurículas. Derrame pericárdico leve Aumento del grosor del intersticio axial.. Tronco de la arteria pulmonar de 38 mm. Restantes grandes vasos mediastínicos de trayecto y calibre normal. Ateromatosis de aorta, vasos supraaórticos y coronarios. Esqueleto torácico sin lesiones infiltrativas ni traumáticas evidentes. Espondilosis multisegmentaria. Gran hernia hiatal con ascenso del fondo, cuerpo y antro gástrico, con adecuado realce parietal. Edema del tejido celular subcutáneo.
IMPRESIÓN DIAGNÓSTICA: Derrame pleural bilateral . Atelectasias pasivas del lóbulo inferior izquierdo, segmentos basales del lóbulo inferior derecho y língula inferior. Cardiomegalia. Derrame pericárdico leve. Signos sugerentes de edema del intersticio axial. Dilatación del tronco de la arteria pulmonar. Gran hernia hiatal. Ateromatosis aortocoronaria.